Tomografía computada de tórax
Hallazgos: No se encontró signos de enfermedad pulmonar intersticial. Mínimo enfisema pulmonar, estable. Árbol tráqueo-bronquial principal permeable. Grandes vasos mediastínicos de trayecto y calibre normales, con placas de ateroma en el arco aortico. Pulmones bien insuflados, sin imágenes de condensación. Opacidad nodular de 3 mm en el segmento apical del lóbulo superior derecho. No se observa derrame pleural ni neumotórax. No se observa linfonodos mediastínicos aumentados de tamaño. Corazón de tamaño normal. Nódulo suprarrenal izquierdo de 13 mm. Estable, con densidad espontánea cercana a 10 UH
Impresión: Diminuto nódulo pulmonar derecho sin cambios. Mínimo enfisema pulmonar, estable. Adenoma suprarenal izquierdo.